TC de tórax
Hallazgos: Se obtuvo buena representación del tronco y las ramas de la arteria pulmonar. No se observan defectos de llenado sugerentes de trombos. Calibre del tronco de la arteria pulmonar alcanza 2,3 cm. La relación entre el diámetro del ventrículo derecho y el ventrículo izquierdo es menor a 1. No se observa derrame pericárdico. Condensación atelectásica de segmentos basales de ambos lóbulos inferiores asociado a derrame pleural bilateral de carácter leve a moderado. Enfisema paraseptal y centrolobulillar bilateral de predominio en lóbulos superiores. El calibre de las arterias bronquiales se encuentra dentro de lo normal. Leve cantidad de neumoperitoneo en hemiabdomen superior asociado a signos de gastrectomía total y tubos de drenaje en lecho gástrico.
Impresión: Examen negativo para TEP. Derrame pleural bilateral de carácter leve a moderado. Enfisema pulmonar.